Tomografía computada de tórax
Hallazgos: Árbol traqueo-bronquial principal permeable. Pulmones adecuadamente insuflados, sin imágenes de condensación. Algunos nódulos pulmonares no mayores de 4 mm, de contornos bien delimitados. Derrame pleural intracisural de la cisura mayor derecha y organizado en el receso vertebral ipsilateral. Impresiona residual de la cirugía previa. Pericardio sin alteraciones. Corazón de tamaño normal. Ateromatosis cálcica coronaria. Grandes vasos mediastínicos de trayecto y calibre normales. Ateromatosis cálcica aórtica y de vasos supraaórticos. Cambios post-cirugía de revascularización miocárdica. Linfonodos calcificados paratraqueal inferior, infracarinal e hiliar derecho, de hasta 10 mm. Lesiones osteoblásticas en los cuerpos vertebrales lumbares. Esternón presenta lesiones osteoblásticas en el manubrio y en el cuerpo. Cambios degenerativos de la columna dorsal. Alambres de esternotomía. Marcapasos en pared torácica anterior izquierda con electrodos en aurícula y ventrículo derechos.
Impresión diagnóstica: Lesiones osteoblásticas de columna y esternón compatibles con implantes secundarios. Pequeños nódulos pulmonares inespecíficos. Derrame pleural derecho en la cisura y adyacente a la superficie mediastínica, residual. Ateromatosis aortocoronaria y de vasos supraaórticos.